Tomografía computada de tórax
Descripción de hallazgos: Árbol traqueo-bronquial principal permeable. Pequeño traqueocele posterolateral derecho, sin cambios. No observo imágenes de condensación ni nódulos pulmonares de morfología sospechosa. Superficies pleurales y pericardio sin alteraciones. Corazón de tamaño normal. Grandes vasos mediastínicos de calibre conservado. No se identificaron linfonodos mayores de 10 mm. Reservorio de quimioterapia pectoral derecho con extremo distal del catéter en vena cava superior. Esófago torácico con contenido aéreo. Esqueleto torácico sin lesiones de aspecto agresivo.
Impresión: Examen sin evidencias de diseminación torácica.